TOMOGRAFÍA COMPUTADA DE TÓRAX

HALLAZGOS:
Artefacto por movimiento respiratorio, que disminuye la calidad del estudio. Vía aérea principal permeable. Traqueostomía, bien posicionada. Marcado ascenso del hemidiafragma derecho, por atelectasia combinada de lóbulo medio y lóbulo inferior derecho. No se observa focos de condensación. No se identifica derrame pleural. Aumento de calibre del tronco pulmonar, mide 33 mm. Calcificaciones parietales aórticas. Corazón de tamaño normal, no se observa derrame pericárdico. Leve calcificación de arterias coronarias. No se identifica adenopatías mediastínicas. Catéter central izquierdo con extremo distal en vena cava superior. Sonda enteral avanzada a abdomen. Esqueleto torácico sin lesiones infiltrativas.

IMPRESIÓN DIAGNÓSTICA:
Atelectasia del lóbulo medio y lóbulo inferior derecho. Ateromatosis aortocoronaria. Aumento de calibre de la arteria pulmonar.